INFORME DE TC DE TÓRAX

HALLAZGOS:
Árbol traqueo-bronquial principal permeable. No se observa focos de condensación ni nódulos mayores de 6 mm. Atelectasias bibasales. No se observa derrame pleural ni pericárdico. Corazón de tamaño aumentado, con relación VD/VI, mayor a 1. Dilatación del tronco de la arteria pulmonar, mide 32 mm. Defecto de llene lineal en rama segmentaria del lóbulo superior izquierdo y subsegmentaria basal posterior del lóbulo inferior derecho compatible con trombo de aspecto crónico. Resto de grandes vasos mediastínicos de trayecto y calibre normales. Ateromatosis cálcica en arco aórtico y aorta descendente. Catéter venoso derecho con extremo distal en vena cava superior. No se observan adenopatías mediastínicas. Esqueleto torácico sin lesiones infiltrativas. Nódulo tiroideo de 15 mm a nivel del istmo.

IMPRESIÓN DIAGNÓSTICA:
Signos de tromboembolismo pulmonar crónico bilateral. Signos de hipertensión pulmonar. Ateromatosis cálcica aórtica. Nódulo tiroideo.